Hallazgos:
Árbol tráqueo-bronquial principal permeable. Engrosamiento de paredes bronquiales bilaterales. Grandes vasos mediastínicos de trayecto y calibre normal. Pulmones bien insuflados, sin imágenes de condensación ni nódulos. Moderado enfisema paraseptal y centrolobulillar y algunas bulas bilaterales de predominio en los lóbulos superiores. Se observa patrón reticular bilateral de predominio periférico y basal, asociado a bronquiolectasias y paralización. No se observa derrame pleural. No se observa linfonodos mediastínicos aumentados de tamaño. Corazón de tamaño normal. Placas de ateroma calcificado en arco aórtico. Aumento de calibre de la arteria pulmonar, mide 37 mm en el tronco. Esqueleto óseo sin lesiones de aspecto agresivo.

Impresión:
Moderado enfisema pulmonar bilateral asociado a fibrosis con patrón consistente con UIP. Aumento de calibre de la arteria pulmonar sospechoso de hipertensión. Ateromatosis aórtica.